Tomografía computada de tórax

Descripción de hallazgos:
Vía aérea principal permeable. No se observa focos de condensación ni nódulos pulmonares de carácter sospechoso. Tampoco se identifica derrame pleural ni neumotórax. Grandes vasos mediastínicos permeables y de calibre normal. Corazón de tamaño normal, no se observa derrame pericárdico. No se identifican adenopatías. Sin lesiones óseas de carácter traumático o destructivo.

Impresión:
Sin hallazgos de significado patológico.